Tomografía computada de tórax
Descripción de hallazgos: Derrame pleural derecho, sospecha de congestión, distress respiratorio y atelectasia. Hallazgos. Vía aérea principal permeable. Atelectasia completa del lóbulo inferior derecho. Focos de vidrio esmerilado parcheados peribroncovasculares y periféricos bilaterales, con mayor compromiso del lóbulo superior izquierdo. Derrame pleural derecho moderado, con densidad de agua y sin signos de loculación. Grandes vasos mediastínicos de calibre conservado. Catéter central izquierdo con extremo en vena cava superior. Corazón de tamaño normal. Mínima cantidad líquido pericárdico. Adenopatía paracardíaca derecha de 8 mm. Signos de daño hepático crónico asociado a esplenomegalia y leve ascitis. Edema de la pared toracoabdominal. Sin lesiones óseas de carácter infiltrativo.
Impresión: Focos de vidrio esmerilado bilaterales, que pueden ser origen inflamatorio. Moderado derrame pleural derecho. Atelectasia lobar inferior derecha. Adenopatía paracardíaca derecha.